TC de tórax
Descripción de hallazgos: Árbol traqueo-bronquial principal permeable. Pulmones adecuadamente insuflados, sin imágenes de condensación. Nódulo subsólido de 5 mm en el lóbulo superior derecho (Imagen 81), sin cambios respecto a estudio previo (y desde el 2018). Superficies pleurales y pericardio sin alteraciones. Corazón de tamaño normal. Calcificaciones coronarias. Falta de representación de la yugular interna derecha, sin cambios respecto a estudio previo y probablemente en contexto de trombosis antigua. El resto de los grandes vasos mediastínicos son de trayecto y calibre normales. Placas ateromatosas calcificadas en aorta. No se observan linfonodos mediastínicos aumentados de tamaño. Reservorio de quimioterapia en la región pectoral derecha, con extremo distal del catéter en vena cava superior. Espondilosis dorsal. No se observa lesiones óseas agresivas.
Impresión diagnóstica: Nódulo subsólido del lóbulo superior derecho, sin cambios. Ateromatosis aortocoronaria. Resto sin cambios.